Hallazgos: Se explora dirigidamente el territorio de la arteria pulmonar. Todos los vasos explorados presentan calibre normal y adecuada llene con el contraste, sin defectos endoluminales sugerentes de tromboembolismo. Tráquea y bronquios de calibre normal, permeables. No se identifican lesiones nodulares pulmonares ni áreas de condensación. Granuloma calcificado de 7 mm en lóbulo inferior derecho. No hay evidencia de neumotórax ni derrame pleural. Discreta área de fibrosis focal del lóbulo inferior derecho en relación a entesofito. Corazón de tamaño y configuración normales. Calcificación en plano valvular aórtico. Arteria pulmonar de calibre normal. Aorta de calibre y trayecto normales, con placas de ateroma calcificadas en las paredes. Tronco vasculares supraaórticos elongados, permeables. No se identifican adenopatías en mediastino ni axilares. Linfonodo calcificado subcarinal en hilio pulmonar derecho . Trayecto cutáneo dorsal derecho con angulación caudal que se extiende hasta región escapular. Leve edema muscular del redondo menor asociado a pequeño hematoma organizado de 15 mm. No hay extravasación del contraste administrado. Rasgo de fractura en cuerpo escapular derecho no consolidada a nivel del trayecto de herida corto punzante. no se identifican otras lesiones óseas. Aneurisma de arteria segmentaria renal derecha asociada a calcificaciones parietales de 11 mm como hallazgo incidental. Pequeña hernia de la pared abdominal anterior supraumbilical no complicada.
Impresión diagnóstica: Examen negativo para tromboembolismo pulmonar. Control traumatismo penetrante dorsal derecho. Fractura no desplazada del cuerpo escapular derecho. Edema y hematoma organizado del músculo redondo menor ipsilateral. Ateromatosis aórtica. Calcificación valvular aórtica.